INFORME DE TC DE TÓRAX

HALLAZGOS:
Vía aérea principal permeable. No se observa focos de condensación. Disminución de tamaño del nódulo sólido del segmento anterior del lóbulo superior izquierdo, mide 3 mm y medía 5 mm. Los restantes pequeños nódulos pulmonares bilaterales no mayores de 4 mm de predominio superior en general no han variado. Se ha resuelto el derrame pleural izquierdo y la atelectasia parcial del lóbulo inferior izquierdo, persistiendo sólo bandas atelectásicas en las bases. Grandes vasos mediastínicos permeables y de calibre normal. Corazón de tamaño normal, no se observa derrame pericárdico. Linfonodos mediastínicos normales. Esqueleto torácico sin lesiones de aspecto agresivo.

IMPRESIÓN:
Resolución del derrame pleural izquierdo. Disminución de tamaño de un nódulo pulmonar del lóbulo superior izquierdo y estabilidad de los restantes nódulos.